Hallazgos: Tráquea y bronquios principales permeables. Signos de fibrosis pulmonar caracterizados por bronquiectasias y bronquiolectasias por tracción y extensa panalización de oclusión periférica, con predominio en lóbulo medio, língula y las porciones anterolaterales de los lóbulos inferiores, sin cambios significativos respecto a estudio previo. Enfisema centrolobulillar y paraseptal leve. No se observan nódulos sospechosos ni focos de condensación. No se observa derrame pleural ni neumotórax. Corazón de tamaño normal. Calcificaciones coronarias. No se observa derrame pericárdico. Grandes vasos mediastínicos de trayecto y calibre conservado. Ateromatosis calcificada del arco aórtico, vasos supraaórticos y aorta descendente. No se observan linfonodos mediastínicos aumentado de tamaño. Hernia de Bochdalek bilateral. Hipercifosis dorsal, sin lesiones óseas de carácter agresivo.
Impresión: Enfermedad pulmonar difusa fibrosante con patrón UIP, asociado a leve enfisema pulmonar, sin cambios significativos respecto a estudio previo. Ateromatosis calcificada aórtica y coronaria.